Hallazgos: Árbol tráqueo-bronquial principal permeable. Grandes vasos mediastínicos de trayecto y calibre normal. Aorta con calcificaciones parietales. Pulmones bien insuflados, sin sombras de condensación. Pequeña línea atelectásica en la língula. Nódulo de 2 mm de diámetro en segmento anterior del lóbulo superior derecho, no visible en control previo. Los restantes nódulos pulmonares subcentimetricos no han variado de tamaño, salvo uno del segmento superior del lobulo inferior derecho que ha desaparecido. No se observa derrame pleural. No se observa linfonodos mediastínicos aumentados de tamaño. Corazón de tamaño normal.
Impresión: Nódulo de 2 mm de diámetro en segmento anterior del lóbulo superior derecho, no presente en tomografía previa. Pequeños nódulos menores de 4 mm de naturaleza indeterminada, estables en tamaño. Ateromatosis aórtica.